TC de tórax

Hallazgos:
Tráquea y bronquios fuentes permeables, de calibre normal. Atelectasia parcial del lóbulo inferior derecho. Derrame pleural derecho moderado, con densidad de agua, sin signos de loculación, presenta una imagen de mayor densidad, a nivel del arco posterior entre la séptima y novena costilla, en posición declive, de aproximadamente 47 mm, la que presenta imagen vesicular de 15 mm en su espesor. No se observa foco de condensación ni neumotórax. Corazón de tamaño normal. Sin derrame pericárdico. Grandes vasos mediastínicos de trayecto y calibre conservado. El tronco de la arteria pulmonar mide 27 mm. Ateromatosis calcificada en arco aórtico y vasos coronarios. No se observa lesiones óseas traumáticas ni infiltrativas. Gran quiste hidatídico subdiafragmático derecho, presenta múltiples vesículas y gruesas calcificaciones irregulares en la región central, hacia anterior tiene pérdida de su morfología redondeada y la imagen intrapleural derecha antes descrita es similar a las vesículas del quiste. Adenopatías paracardíacas derechas de hasta 8 mm.

Impresión diagnóstica:
Derrame pleural derecho moderado, que, por sus características, es altamente sugerente de quiste hidatídico hepático roto al espacio pleural. Ateromatosis aortocoronaria. Adenopatías paracardíacas derechas.